Informe de TC de tórax

Descripción de hallazgos:
Tráquea y bronquios principales permeables. Pulmones hipoinsulfados. Opacidades nodulares centrolobulillares atenuación en vidrio esmerilado bilaterales de predominio en lóbulos inferiores, particularmente a derecha, asociado focos de condensación periféricos. Nódulos centrolobulillares basales derechos, algunos de ellos con configuración en "árbol en brote" No se observa derrame pleural. Corazón de tamaño normal. Pericardio sin alteraciones. Grandes vasos mediastínicos de trayecto conservado. Marcada ateromatosis cálcica aórtica, supra-aórtica, coronaria. Linfonodo paratraqueal bajo de 9 mm. No se observan otros linfonodos mediastínicos aumentados de tamaño. Pequeño linfonodo epipericárdico derecho de 5 mm. Sonda enteral bien posicionada. Cambios degenerativos de la columna dorsolumbar.

Impresión diagnóstica:
Focos de relleno alveolar bilaterales, mayor a derecha asociados a nódulos centrolobulillares en contexto inflamatorio - Infeccioso. Marcada enfermedad ateromatosa calcificada según lo descrito.